Tomografía computada de tórax
Descripción de hallazgos: Árbol traqueo bronquial principal permeable. Nódulo sólido en el lóbulo medio de 6 mm de diámetro, sin cambios. Algunos pequeños nódulos bilaterales entre los que destacan uno de 3 mm (imagen 111) en segmento basal posterior del lóbulo inferior derecho, otro de 2 mm en el segmento apical del lóbulo superior derecho (imagen 38) y uno de 2 mm en segmento lingular superior (imagen 79), sin cambios. Sin evidencias de condensación ni derrame pleural. No se observa neumotorax. Banda atelectásica basal izquierda. Grandes vasos mediastínicos de trayecto y calibre normales. Aorta con calcificaciones parietales. Corazón de tamaño normal. No se observan adenopatías mediastínicas. Fractura del cuerpo vertebral de la 9° vértebra dorsal por aplastamiento, no presente en examen previo. Disminución de altura del cuerpo vertebral T5. Secuelas de fractura del cuerpo del esternón.
Impresión: Pequeños nódulos pulmonares bilaterales, sin cambios en relación a TC previo. Fractura por aplastamiento de cuerpo vertebral de T9. Ateromatosis de la aorta.